TC de tórax
Descripción de hallazgos: Árbol traqueo-bronquial principal permeable con bronquiectasias cilíndricas y varicosas bilaterales, sin cambios. Bandas atelectásicas subsegmentarias de ambos lóbulos inferiores y del lóbulo medio. Se ha resuelto la condensación y atelectasia del lóbulo inferior derecho. Tenue opacidad pulmonar bilateral en vidrio esmerilado asociado a formaciones quísticas bilaterales de hasta 55mm en lóbulo inferior derecho, sin cambios. Nódulos pulmonares bilaterales de hasta 25 mm, algunos con calcificaciones en su interior, sin cambios significativos. Sutura metálica en la periferia del lóbulo inferior derecho. Superficies pleurales y pericardio sin alteraciones. Se ha resuelto el derrame pleural bilateral. Corazón de tamaño normal. Grandes vasos mediastínicos de trayecto y calibre normales. No se observa linfonodos mediastínicos aumentados de tamaño. Cambios postquirúrgicos del esófago distal con anastomosis esófago-enteral. Reservorio de quimioterapia en hemitórax izquierdo con su extremo distal en vena cava superior. Esqueleto toráxico sin lesiones traumáticas ni sustitutivas.
Impresión diagnóstica: Nódulos pulmonares bilaterales parcialmente calcificados, sin cambios. Enfermedad pulmonar difusa expresada como vidrio esmerilado, bronquiectasias y quistes, estable.